Hallazgos: Vía aérea principal permeable. Bula apical derecha de 33 mm de diámetro mayor. No se observa focos de condensación ni nódulos pulmonares mayores de 6 mm. Superficies pleurales sin alteraciones. Corazón de tamaño normal. Pericardio normal. Grandes vasos mediastínicos de trayecto y calibre normales. No se observan linfonodos mediastínicos aumentados de tamaño. Fractura parcialmente consolidada del 9º arco costal derecho. No se identifica otras lesiones traumáticas ni infiltrativas en el esqueleto torácico.
Impresión: Fractura del 9º arco costal con signos de consolidación en evolución.